Informe de TC de tórax

Descripción de hallazgos:
Tráquea, vía aérea central permeables, sin lesiones luminales. Pulmones bien expandidos, con enfisema pulmonar de carácter leve y distribución preferente en lóbulo superiores, asociado a tenue aumento de la densidad no homogéneo, en vidrio esmerilado. En ambos campos pulmonares son visibles imágenes de engrosamiento difuso de las paredes bronquiales. Nódulo aplanado de 7 mm. en segmento superior del lóbulo inferior derecho y otro nódulo hacia posterior en este mismo segmento, de 4 mm. (imagen 165). Nódulo de 4 mm. basal antero-medial lóbulo inferior izquierdo (imagen 180). Opacidades aplanadas en torno a la cisura menor a derecha y cisura mayor a izquierda. En el mediastino no observo adenopatías o masas. Corazón y grandes vasos de calibre y trayecto normales. No observo derrame pleural o pericárdico. IMPREISÓN TOMOGRÁFICA: Nódulos pulmonares bilaterales de aspecto indeterminado. Enfisema pulmonar de carácter leve asociado a focos de atenuación en vidrio esmerilado que posiblemente representan componente de neumonía descamativa asociada. Se sugiere controlar con tomografía computada en seis meses.